DESCRIPCIÓN DE HALLAZGOS: Árbol traqueo bronquial principal permeable. Leve dilatación bronquiolar en los lóbulos superiores. Pulmones sin imágenes de condensación. No se observan nódulos pulmonares de aspecto sospechoso. Bandas atelectásicas en lóbulo medio y lóbulos inferiores. No se observa derrame pleural. Superficies pleurales y pericardio sin lesiones No se observa derrame pleural. Corazón de tamaño normal. Calcificaciones en arterias coronarias. Grandes vasos mediastínicos de trayecto normal. Dilatación de la aorta ascendente, mide 42 mm, y dilatación de tronco de arteria pulmonar, mide 39 mm. Placas de ateroma con algunas calcificaciones parietales en aorta descendente. Linfonodos mediastínicos de tamaño normal. Reservorio de quimioterapia en plano subcutáneo de región pectoral derecha con extremo distal de catéter en vena cava superior.
IMPRESIÓN DIAGNÓSTICA: Examen sin hallazgos de diseminación torácica. Signos de hipertensión pulmonar. Dilatación de la aorta ascendente. Ateromatosis aortocoronaria.